Antecedentes clínicos: Examen solicitado para TAVI.
Hallazgos: Placas de ateroma en la pared aórtica que predominan en el cayado, la aorta abdominal y también en arterias ilíacas comunes. No se observan signos de estenosis. Gruesas calcificaciones y engrosamiento de la válvula aórtica. Las calcificaciones se proyectan hacia el anillo valvular. El índice de calcio en es de 6364 unidades Agatston. La planimetría es de 0,97 mm2 Corazón aumentado de tamaño a expensas de las cavidades izquierdas. Las medidas de la aorta son las siguientes: Anillo valvular: 36 x 29 mm (perímetro: 99 mm; área: 712 mm².). Región sinusal: 40 mm (diámetro máximo). Unión sinotubular: 29 mm. Ascendente: 35 mm. Cayado: 27 mm. Descendente: 27 mm. Suprarrenal: 23 mm. Infrarrenal: 15 mm. Ilíaca común derecha: 7 mm Ilíaca común izquierda: 6,6 mm. Femoral derecha: 7 mm. Femoral izquierda: 6,4 mm. La distancia desde la raíz a la coronaria izquierda es de 16 mm y a la CD de 17 mm. Signos de edema pulmonar intersticial. Derrame pleural bilateral mayor a derecha. Hígado de tamaño normal, sin lesiones. Vesícula y vía biliar normales. Páncreas, bazo y glándulas suprarrenales normales. Atrofia renal derecha. Quiste renal derecho de 4,1 cm. Riñón izquierdo de tamaño y morfología normal. Vejiga distendida sin imágenes patológicas. El tubo digestivo no se observan engrosamientos parietales o dilatación. Líquido libre intraabdominal principalmente perihepático y en la excavación pelvianas. Linfonodos mediastínicos y abdominales normales. Estructura ósea sin lesiones destructivas o infiltrativas.
Impresión: Valvulopatía aórtica con signos de estenosis. Gruesas calcificaciones en la válvula aórtica que se proyectan al anillo valvular. Cardiomegalia. Dilatación de cavidades izquierdas. Signos de edema intersticial. Leve derrame pleural bilateral mayor a derecha. Atrofia renal derecha. Quiste renal derecho. Líquido libre intraabdominal